TC DE TÓRAX
HALLAZGOS: Tráquea y bronquios principales permeables. Pulmones adecuadamente insuflados, sin imágenes de condensación ni nódulos pulmonares sospechosos. Grandes vasos mediastínicos de calibre y trayecto conservados. Pericardio y superficies pleurales sin alteraciones. Corazón de tamaño normal. No se identifican linfonodos mediastínicos ni hiliares aumentadas de tamaño. Linfonodos axilares izquierdos calcificados. Esqueleto torácico sin lesiones de aspecto destructivo ni infiltrativo evidentes. No se observan alteraciones significativas del esternón ni de las articulaciones conndroesternales. Leve tilt esternal menor a 9°, sin determinar protrusión esternal anterior significativa. Músculos pectorales mayores simétricos.
IMPRESIÓN DIAGNÓSTICA: Examen sin hallazgos patológicos significativos.